Tomografía computada de tórax

Hallazgos:
Árbol tráqueo-bronquial principal permeable. Engrosamiento de paredes de traquea y bronquios. Pequeña imagen nodular en tercio distal de la traquea en su pared antero lateral izquierda, que se modifica en adquisición posterior a tos, sugerente de corresponder a secreciones. Mútliples nódulos y opacidades focales bilaterales menores a 5 mm de predominio en lóbulos superiores que no presentan cambios respecto a examen previo. Persiste nódulo en lóbulo medio que mide 6 mm. No se observa derrame pleural. Grandes vasos mediastínicos de trayecto y calibre normal. No se observa linfonodos mediastínicos aumentados de tamaño. Corazón de tamaño normal.

Impresión:
Múltiples nódulos y opacidades focales bilaterales sin cambios significativos. Nódulo indeterminado en lóbulo medio sin cambios.